Informe de TC de tórax

Descripción de hallazgos:
Al compara con estudio de enero del 2012 se observa un leve aumento de la opacidad en vidrio esmerilado, visibles en ambos campos pulmonares. El resto de las alteraciones permanecen sin cambios. No se han agregado imágenes de panalización, nódulos ni focos de condensación. Superficies pleurales normales. Grandes vasos de trayecto normal. La aorta ascendente mide 31 mm y la aorta descendente 26 mm. El tronco de la arteria pulmonar principal mide 30 mm. Corazón de tamaño normal. Linfonodos mediastínicos levemente aumentados de tamaño, sin variaciones al comparar con estudio anterior.

Impresión:
Enfermedad pulmonar intersticial difusa con leve aumento de las opacidades en vidrio esmerilado al comparar con estudio anterior.